Informe de TC de tórax
Antecedentes clínicos: Obs. tromboembolismo pulmonar.
Hallazgos: Examen técnicamente adecuado, con buena opacificación de la arteria pulmonar y sus ramas. No se observan defectos de llene en el árbol arterial pulmonar compatibles con trombos. Tronco de la arteria pulmonar de 19 mm de diámetro. Corazón de tamaño normal, con relación VD/VI < 1. Grandes vasos mediastínicos sin alteraciones. Vía aérea central permeable, se identifican múltiples atelectasias cilíndricas y algunas varicosas en todos lódulos del pulmón derecho. Atelectasia de los segmentos apical y posterior del lóbulo superior derecho, sin cambios con respecto estudio previo y actualmente se han agregado atelectasias de los segmentos basal anterior y basal medial del lóbulo inferior derecho. En los segmentos basales del lóbulo inferior derecho se identifican múltiples nódulos de distribución centrolobulillar, algunos de ellos con morfología de árbol en brote, que confluyen y forman nódulos algunos de ellos cavitados, el mayor mide 32 mm ubicada en segmento basal posterior, de mayor tamaño con respecto a estudio previo y presenta un contenido denso en su porción declive. Condensación atelectásica del segmento superior del lóbulo inferior derecho. Engrosamientos pleuropulmonares en ambos ápices. No se observa derrame pleural Grandes vasos mediastínicos de calibre normal. Placas de ateroma hipodensas en la aorta descendente. No se observa adenopatías. Nódulos tiroideos bilaterales. Cambios postquirúrgicos por mastectomía derecha No se observa lesiones óseas destructivas. Dilatación de la vía biliar, que mide 9 mm, sin variación significativa con respecto al estudio previo.
Impresión: Examen sin evidencias de tromboembolismo pulmonar. Múltiples nódulos de distribución centrolobulillar confluentes, con nódulos cavitados en lóbulo inferior derecho asociado a foco de condensación atectáscia, considerar dentro del diagnóstico diferencial infección por gérmenes atípicos y neoplasia. Se sugiere controlar. Atelectasia crónica parcial del lóbulo superior e inferior derecho. Nódulos tiroideos. Leve dilatación de la vía biliar.